TOMOGRAFÍA COMPUTADA DE TÓRAX

DESCRIPCIÓN DE HALLAZGOS:
Tráquea y bronquios principales permeables. No se observa imágenes de condensación ni nódulos pulmonares de aspecto sospechoso. Pequeños nódulos calcificados bilaterales, benignos. Pequeño nódulo sólido subpleural en el segmento basal lateral del lóbulo inferior derecho, mide 4 mm (imagen 220). Derrame pleural leve izquierdo. Grandes vasos mediastínicos de calibre conservado. Origen bovino del tronco braquiocefálico derecho. Corazón de tamaño normal. Pericardio sin alteraciones. Linfonodo mediastínicos de tamaño normal. Esqueleto torácico sin lesiones de aspecto agresivo. Cambios degenerativos en columna dorsal. Pequeña hernia diafragmática posteromedial izquierda con contenido adiposo.

IMPRESIÓN:
Derrame pleural izquierdo leve. Pequeño nódulo pulmonar derecho de naturaleza indeterminada.